Tomografía computada de tórax
Hallazgos: Árbol traqueo-bronquial principal permeable. En el segmento superior del lóbulo inferior derecho se identifica una imagen de condensación con algunas burbujas de gas en su interior, asociado a imágenes nodulares adyacentes, de hasta 11 mm, que determinan desplazamiento y estenosis de ramas bronquiales subsegmentarias. Atelectasias subsegmentarias bibasales, de mayor tamaño izquierda. Moderado derrame pericárdico, de densidad líquida. No se identifica derrame pleural. Corazón de tamaño normal. Arteria pulmonar de calibre aumentado, mide 33 mm. El resto de los grandes vasos mediastínicos es de calibre normal. Adenopatía hiliar derecha de 12 mm. Difusa disminución de la densidad y trabeculado óseo de la columna vertebral, asociado a múltiples lesiones osteolíticas, más evidente en el cuerpo vertebral de T9, donde se asocia a componente de partes blandas y fractura en hueso patológico. Nódulo hipodenso tiroideo izquierdo, de 21 mm de diámetro mayor, en el plano axial. Catéter con reservorio de quimioterapia con extremo distal insinuado en aurícula derecha.
Impresión: Imagen de condensación cavitada en lóbulo inferior derecho asociado a imágenes nodulares adyacentes, que pueden estar en el contexto de implantes secundarios. Atelectasias subsegmentarias bibasales. Moderado derrame pericárdico. Arteria pulmonar de calibre aumentado. Adenopatía hiliar derecha. Lesiones osteolíticas de la columna vertebral compatible con compromiso secundario. Nódulo tiroideo izquierdo.